INFORME DE TC DE TÓRAX
HALLAZGOS: Árbol traqueo-bronquial principal permeable. Leve engrosamiento de las paredes bronquiales. Pulmones sin imágenes de condensación ni nódulos mayores de 5 mm. Opacidades reticulares en segmentos basales y posteriores, que a derecha se asocian a algunas áreas en vidrio esmerilado y pequeñas bronquiectasias y bronquiolectasias por tracción. Atelectasias subsegmentarias bibasales y en segmento el lingular. Leve enfisema paraseptal y centrolobulillar. Superficies pleurales y pericardio sin alteraciones. Leve derrame pericárdico. Corazón de tamaño normal. Grandes vasos mediastínicos de calibre normales. Aorta elongada con placas calcificadas en arco aórtico, aorta descendente y arterias coronarias. No se observa linfonodos mediastínicos aumentados de tamaño. Menor densidad ósea del esqueleto torácico, sin lesiones infiltrativas evidentes. Fracturas por aplastamiento de los cuerpos vertebrales T2 y L1, en éste último nivel con un fragmento óseo y fenómenos reparativos que disminuyen focalmente la amplitud del canal espinal, sin una evidente masa de partes blandas asociada. Fracturas antiguas costales derechas y del manubrio esternal. Fracturas costales izquierdas, en la cuarta costilla con signos reparativos en evolución. Dilatación de la vía biliar extrahepática de hasta 10 mm, sin un factor obstructivo identificable. Pequeño nódulo suprarrenal derecho de 10 UH de densidad, con aspecto de adenoma y pequeña imagen densa renal cortical derecha de 6 mm. Lesión quística homogénea retroperitoneal izquierda, en relación a la corteza renal izquierda. Mide 40 x 86 mm.
IMPRESIÓN: Opacidades en vidrio esmerilado basales derechas inespecíficas, que podrían corresponder a un compromiso inflamatorio. Leve enfisema pulmonar. Leve derrame pericárdico. Ateromatosis aortocoronaria. Osteopenia y fracturas por aplastamiento de los cuerpos vertebrales T2 y L1, en éste último nivel con menor amplitud focal del canal espinal. Dilatación de la vía biliar extrahepática de causa no evidente.